DESCRIPCIÓN DE HALLAZGOS: Cambios cicatriciales en la región apical del pulmón derecho. Bulas apicales bilaterales. Pequeños nódulos pulmonares derechos menores de 4 mm, sin cambios al comparar con estudio del año 2010. No se observan otros nódulos. Grandes vasos mediastínicos de trayecto y calibre conservado. Placas de calcio en la pared aórtica. Corazón de tamaño normal. Pericardio sin alteraciones. Linfonodos hiliares y mediastínicos normales.
IMPRESIÓN: Pequeños nódulos pulmonares sin cambios al comparar con estudio anterior. Cambios cicatriciales en el ápice del hemitórax derecho en relación a un nódulo resecado. Arterioesclerosis aórtica.